Tomografía computada de tórax

Antecedentes:
Melanoma.

Hallazgos:
Vía aérea permeable. Leve engrosamiento paredes bronquiales de contorno liso y bien definido. Escasas imágenes de enfisema pulmonar. Tenues nódulos centrolobulillares superiores No se observan focos de condensación o nódulos sospechosos. Opacidades en vidrio esmerilado y lineales irregulares periféricas bilaterales posteriores, principalmente en relación a los lóbulos inferiores, que persisten en prono son compatibles con una enfermedad intersticial. El patrón se asocia a algunas bronquiolectasias posteriores bilaterales. No se observa derrame pleural. Aorta y arteria pulmonar de calibre conservado. Placa de calcio en el cayado aórtico. Arteria pulmonar de calibre normal. Corazón de tamaño normal. Linfonodos hiliares y mediastínicos sin alteraciones. Esófago normal. Estructura ósea sin lesiones.

Impresión:
Examen sin evidencia de diseminación torácica. Leve enfisema pulmonar y signos de bronquiolitis respiratoria. Signos de enfermedad pulmonar intersticial inicial que podría estar relacionada al tabaco, sin embargo la presencia de dilataciones bronquiales no permite descartar una enfermedad fibrosante.